INFORME DE TC DE TÓRAX
HALLAZGOS: Arbol traqueobronquial principal permeable. Moderado derrame pleural bilateral de densidad líquida, algo mayor a derecha y que determina atelectasia prácticamente completa de ambos lóbulos inferiores y subsegmentarias del aspecto posterior de ambos lóbulos superiores y del segmento lateral del lóbulo medio. Discreto engrosamiento liso de los septos adyacentes al derrame. No se identifican imágenes de condensación ni nódulos mayores de 5 mm. Granuloma calcificado basal izquierdo de 4 mm. Corazón de tamaño normal. Grandes vasos mediastínicos de trayecto y calibre normales. Placas ateromatosas hipodensas en arco aórtico y vasos supraaórticos, con algunas calcificaciones parietales aórticas. Linfonodos mediastínicos menores de 10 mm. No se identifican lesiones agresivas evidentes en esqueleto torácico. Cambios degenerativos de columna dorsal. Catéter venoso central izquierdo, con extremo distal en vena cava superior. Sonda enteral infra diafragmática.
IMPRESIÓN: Derrame pleural bilateral moderado asociado a atelectasias de ambos lóbulos inferiores. Ateromatosis aórtica y de vasos supraaórticos.